TC de tórax

Hallazgos:
Árbol traqueo-bronquial principal permeable. No se observan focos de condensación ni nódulos mayores a 4 mm. Tenues imágenes en vidrio esmerilado bibasales, de mayor expresión en el lóbulo inferior izquierdo. Presencia de retículo hacia las zonas de declive en ambos campos pulmonares, sin un claro gradiente apico basal. Atelectasias subsegmentarias bibasales. Engrosamientos pleurales apicales bilaterales, asociado a bronquiectasias por tracción y escaso retículo. Pericardio sin alteraciones. Corazón de tamaño aumentado. Dilatación del tronco de la arteria pulmonar de 47 mm. Restantes grandes vasos mediastínicos de trayecto y calibre normales. Ateromatosis cálcica marginal de aorta torácica y de vasos supra aórticos. Linfonodos mediastínicos calcificados, reflejando probablemente enfermedad granulomatosa antigua. Severa escoliosis dorsolumbar de convexidad derecha. Fracturas costales de aspecto antiguo en los arcos costales 9-10 y 11 a izquierda y 11 y 12 a derecha. Probables secuelas de fracturas claviculares. Vesícula en porcelana, con múltiples cálculos en su interior.

Impresión:
Examen sin evidencia de complicación traumática aguda torácica. Fracturas costales bajas bilaterales, de aspecto antiguo Dilatación del tronco de la arteria pulmonar, compatible con hipertensión pulmonar ya conocida. Cardiomegalia. Retículo hacia segmentos posteriores y zona de declive en ambos campos pulmonares, que pudiese reflejar algún grado de fibrosis, pero cuya caracterización es limitada, en este estudio sin fase en pronación. Vidrio esmerilado bibasal, mayor a izquierda, que puede tener inflamatorio o hipoventilatorio. Ateromatosis cálcica aórtica y de vasos supraaórticos. Vesícula en porcelana. Severa escoliosis dorsolumbar.